TC DE TÓRAX
HALLAZGOS: Examen técnicamente adecuado, con buena opacificación de la arteria pulmonar y sus ramas. Lobectomía del lóbulo superior izquierdo. Atelectasia completa del lóbulo inferior izquierdo. No se observan defectos de llene en el árbol arterial pulmonar compatibles con trombos. No se observa arteria pulmonar izquierda, probablemente post quirúrgica. Tronco de la arteria pulmonar de 28 mm de diámetro. Cámaras cardiacas de tamaño aumentado, asociado a reflujo a venas suprahepáticas del medio de contraste. Además se observan dos imágenes intracavitarias en la aurícula izquierda de hasta 13 mm. Leve derrame pericárdico. Grandes vasos mediastínicos sin alteraciones. No se observan linfonodos mediastínicos aumentados de tamaño. Pulmonar derecho herniado a izquierda. Disminución del volumen en el lóbulo superior derecho, asociado a elementos de fibrosis caracterizado por retículo intralobulillar, bronquiectasias por tracción y vidrio esmerilado Moderado derrame pleural derecho. También se observa leve engrosamiento septal intraxial periférico Signos de mastectomía izquierda. Retracción de la parrilla costal izquierda.
IMPRESIÓN: Examen sin evidencias de tromboembolismo pulmonar. Lobectomía lóbulo superior izquierdo y mastectomía izquierda. Probables trombos intracavitarios en aurícula izquierda. Enfermedad intersticial con elementos de fibrosis del pulmón derecho que pueden estar en el contexto de cambios post radioterapia asociado a linfangitis carcinomatosa. Moderado derrame pleural derecho. Atelectasia completa del lóbulo inferior izquierdo. Cardiomegalia y leve derrame pericárdico.